INFORME DE TC DE TÓRAX
DESCRIPCIÓN DE HALLAZGOS: Tráquea y bronquios de calibre normal, permeables. Retículo periférico bilateral con leve predominio basal, asociado a escasas bronquiolectasias por tracción y algunas bandas parenquimatosas en los lóbulos inferiores, sin panalización. Nódulo sólido de 8 mm en língula con pequeña calcificación periférica. Lóbulo ácigos como variante. No se identifica áreas de condensación. Cisura de la vena ácigos, como variante anatómica No se observa derrame pleural. Corazón de tamaño normal. Calcificaciones coronarias. Arteria pulmonar y aorta de calibre normal. Placas de ateroma calcificadas aórticas. No se identifican adenopatías en mediastino. Hernia hiatal por deslizamiento. Secuelas de fracturas costales derechas y fracturas con signos de consolidación en evolución de séptimo, octavo y noveno arcos costales izquierdos, sin desplazamiento significativo de los segmentos óseos. No se identifica lesiones blásticas. Fractura con acuñamiento anterior del cuerpo vertebral de T12, sin compromiso del muro posterior vertebral.
IMPRESIÓN: Nódulo pulmonar lingular, de naturaleza indeterminada. Enfermedad pulmonar difusa, con elementos de fibrosis, con patrón de posible UIP. Ateromatosis aortocoronaria. Fractura del cuerpo vertebral de T12 y fracturas costales izquierdas. Hernia hiatal.